Hallazgos:
Árbol traqueo bronquial principal permeable. Reservorio de quimioterapia con su extremo distal insinuado en aurícula derecha. No se observan imágenes de condensación ni aparición de nuevos nódulos sospechosos. Nódulo alargado intra cisural a izquierda, con aspecto de linfonodo intrapulmonar, sin cambios. No se observa derrame pleural. Corazón y pericardio sin alteraciones. Grandes vasos mediastínicos de trayecto y calibre normales. No se observa linfonodos mediastínicos aumentados de tamaño. Esqueleto torácico sin lesiones traumáticas ni infiltrativas evidentes.

Impresión:
Examen sin hallazgos sugerentes de diseminación torácica de patología de base. Nódulo intracisural izquierdo con aspecto de linfonodo intrapulmonar, sin cambios.